Hallazgos:
Árbol traqueo-bronquial principal permeable. Lesión nodular de contornos mal definidos en el hilio o pulmonar izquierdo, con realce tras el uso de contraste. Otras de similares características en el segmento apical del lóbulo superior y en el anterior del lóbulo inferior izquierdos. Engrosamiento septal liso y algunos nódulos centrolobulillares en del lóbulo inferior izquierdo. Atelectasia subsegmentaria del lóbulo inferior izquierdo. Numerosas adenopatías mediastínicas, las de mayor tamaño en la cadena paratraqueal derecha de hasta 24 mm. Corazón de tamaño normal. Grandes vasos mediastínicos de trayecto y calibre normales.

Impresión diagnóstica:
Nódulos pulmonares en el hilio, lóbulo superior y lóbulo inferior izquierdo, se asocian a múltiples adenopatías mediastínicas, según lo descrito. Considerar compromiso inflamatorio infeccioso versus proceso neoplasico subyacente. Se sugiere controlar. Atelectasia subsegmentaria en lóbulo inferior izquierdo.